TC de tórax
Hallazgos: Vía aérea principal permeable. No se observa imágenes de condensación. Nódulo sólido de 4 mm en el segmento apicoposterior del lóbulo superior izquierdo (40). Pequeños nódulos pulmonares calcificados bilaterales benignos. Atelectasia parcial del lóbulo medio. Leve engrosamiento pleural liso de hasta 3 mm a derecha, sin calcificaciones. No se identifica derrame pleural. Corazón de tamaño normal, no se observa derrame pericárdico. Grandes vasos mediastínicos de trayecto y calibre normales. Extensas calcificaciones parietales de la aorta, vasos supraaórticos y arterias coronarias. No se observa adenopatías mediastínicas. No se identifica lesiones óseas traumáticas ni destructivas. Espondilosis dorsal. Hemangioma en cuerpo vertebral de C7. Calcificación del tendón supraespinoso derecho. Imágenes quísticas de aspecto degenerativo en ambas glenoides. Nódulos tiroideos bilaterales de hasta 9 mm, algunos calcificados. Calcificación de 6 mm en mama izquierda.
Impresión: Pequeño nódulo pulmonar del lóbulo superior izquierdo, de naturaleza indeterminada. Leve engrosamiento pleural derecho, inespecífico. Atelectasia parcial del lóbulo medio. Extensa ateromatosis aortocoronaria y de vasos supraaórticos.